TC de tórax

Hallazgos:
Vía aérea principal permeable. No se observa focos de condensación. Nódulo sólido de 3 mm en el segmento anterior del lóbulo superior derecho (imagen 186). Pequeño nódulo subpleural de 2 mm en el segmento lateral del lóbulo medio (imagen 230. Nódulo lingular de 5 mm (imagen 234). Pequeño quiste pulmonar subpleural de 5 mm en el lóbulo inferior izquierdo, inespecífico. No se observa derrame pleural. Superficie pleural lisa. Vena yugular interna izquierda pequeña, ¿secuelas de trombosis?. Restantes vasos mediastínicos permeables y de calibre normal. Calcificaciones parietales aórticas. Leve dilatación de arterias bronquiales hasta 3 mm. Corazón de tamaño conservado. Calcificaciones coronarias. No se observa derrame pericárdico. Linfonodos mediastínicos de tamaño normal. Esqueleto torácico sin lesiones traumáticas. Pequeña imagen hipodensa en el cuerpo vertebral T4, bien delimitada, de borde esclerótico, de aspecto no agresivo.

Impresión:
Pequeños nódulos pulmonares bilaterales de naturaleza indeterminada. Ateromatosis aortocoronaria.